Antecedentes clínicos:
Cáncer de recto - sigmoides. Control. Se compara con examen de diciembre de 2015.

Hallazgos:
Vía aérea principal permeable. No se observa focos de condensación ni nódulos pulmonares sospechosos. Pequeño nódulo de 3 mm en el lóbulo superior derecho (imagen 62), otro de 2 mm (imagen 80), sin cambios. No se observa derrame pleural. Grandes vasos mediastínicos permeables y de calibre conservado. Corazón de tamaño normal. Linfonodos mediastínicos normales. Reservorio de quimioterapia subcutáneo pectoral derecho con extremo distal de catéter en vena cava superior. Esqueleto torácico sin lesiones destructivas. Tiroides heterogénea, con nódulo tiroideo izquierdo de 7 mm, sin cambios. Nódulo en el tejido adiposo subcutáneo de la región pectoral derecha, inespecífico y sin cambios.

Impresión diagnóstica:
Examen sin cambios significativos.